Informe de TC de tórax
Hallazgos: Examen técnicamente adecuado, con buena opacificación de la arteria pulmonar y sus ramas. Defecto de llene en arteria lobar inferior izquierda, compatible con trombo. Tronco de la arteria pulmonar de calibre normal (26 mm de diámetro). Cámaras cardiacas de tamaño conservado, con relación VD/VI < 1. Grandes vasos mediastínicos sin alteraciones. Linfonodos mediastínicos aumentados de tamaño con centro hipodenso. Árbol traqueo-bronquial principal permeable. Patrón micronodular de distribución difusa en ambos campos pulmonares Discreto engrosamiento y realce de las hojas pleurales. Derrame pleural bilateral moderado mayor a derecha asociado a atelectasias pasivas de ambos lobulos inferiores.
Impresión: Tromboembolia pulmonar sin signos de sobrecarga ventricular derecha. Hallazgos compatibles con TBC diseminada (adenopatías mediastínicas con centro hipodenso, patrón miliar, compromiso pleural).